Informe de TC de tórax

Hallazgos:
Árbol traqueo- bronquial principal permeable. Engrosamiento difuso de las paredes bronquiales e impactaciones mucosas de vía aérea periférica. Bronquiectasia aislada en el segmento apical del lóbulo superior derecho. Pulmones sin imágenes de condensación. Opacidades nodulares centrolobulillares bilaterales, algunas con distribución en "árbol en brote", que compromete en todo los lóbulos pulmonares, asociadas a pequeños focos de relleno alveolar periférico en segmento medial del lóbulo medio, língula y segmento basal posterior del lóbulo inferior derecho. Leve engrosamiento septal en el lóbulo superior derecho. Patrón en mosaico bilateral que se acentúa en espiración. Atelectasias subsegmentarias en segmento medial de lóbulo medio, lingula y base derecha. Superficies pleurales y pericardio sin alteraciones. Corazón de tamaño conservado. Grandes vasos mediastinicos de trayecto y calibre normales. Presencia de escaso tejido tímico en mediastino anterior. No se observa linfonodos mediastinicos mayores de 10 mm. Esqueleto torácico sin lesiones traumáticas ni infiltrativas evidentes. Pequeña hernia hiatal por deslizamiento.

Impresión diagnóstica:
Signos de enfermedad la vía aérea pequeña, con elementos de bronquiolitis constrictiva y hallazgos compatibles con proceso inflamatorio-infeccioso tolerado. Pequeña hernia hiatal.